Tomografía computada de tórax

Hallazgos:
Árbol traqueo-bronquial principal permeable. Pulmones sin imágenes de condensación ni nódulos sospechosos. Superficies pleurales y pericardio sin alteraciones. Corazón de tamaño normal, con relación VD/VI < 1. Grandes vasos mediastínicos de trayecto y calibre normales. El tronco de la arteria pulmonar con un calibre de 26 mm. En particular, no se identifica defectos de llene de las ramas arteriales pulmonares que sugieran trombos. Como variante anatómica, la arteria vertebral derecha se origina como tercera rama del arco aórtico. No se observa linfonodos mediastínicos aumentados de tamaño. Esqueleto torácico sin lesiones destructivas ni infiltrativas evidentes. Pequeña hernia hiatal, con ascenso de la unión gastroesofágica hacia el tórax. Calcificación puntiforme en la mama derecha.

Impresión diagnóstica:
Pequeña hernia hiatal. Resto del examen sin hallazgos significativos.